TC de tórax
Descripción de hallazgos: Árbol traqueo-bronquial principal permeable. No se observa focos de condensación. Nódulos pulmonares sólidos subpleurales de hasta 9 mm en lóbulo superior derecho, lóbulo medio, lóbulo inferior derecho, sin cambios. No se logra identificar el nódulo en lóbulo inferior izquierdo. Leve enfisema centrolobulillar y paraseptal apical bilateral, sin cambios. Derrame pleural bilateral, moderado a izquierda y leve a derecha, asociado a atelectasias casi completa del lóbulo inferior izquierdo y parcial del lóbulo inferior derecho. También existen atelectasias subsegmentarias en los lóbulos superiores. No hay signos de neumotórax. Corazón de tamaño normal. Calcificaciones en válvula mitral. Imagen calcificada intraauricular derecha de 36 mm, sin cambios. No se observa derrame pericárdico Cambios postquirúrgicos de esternotomía, con cuatro suturas metálicas continuas. Hay una distancia de 3 mm entre los segmentos esternales altos de la esternotomía. Subyacente a esta se identifica una pequeña colección líquida en mediastino anterior de 85 x 10 mm con escasas burbujas de gas, de aspecto postquirúrgico. Corchetes metálicos en pared torácica anterior, en línea media. Mínimo enfisema de partes blandas en la pared torácica anterior izquierda. Grandes vasos mediastínicos de trayecto y calibre conservados. Ateromatosis calcificada aortocoronaria y origen de los troncos supraaórticos. Calcificaciones arciformes intraluminales en vena cava superior e inferior, sin cambios. La vena yugular interna derecha de escaso calibre, sin variaciones. No se identifican linfonodos mediastínicos aumentados de tamaño. Linfonodos hiliares derechos de hasta 12 mm. Esqueleto torácico sin evidencia de fractura ni lesiones óseas destructivas. Catéter yugular izquierdo con extremo distal en vena braquiocefálica izquierda.
Impresión: Cambios postquirúrgicos de cirugía de revascularización miocárdica. Derrame pleural bilateral, moderado a izquierda y leve a derecha, asociado atelectasia de lóbulos inferiores. Ateromatosis calcificada aortocoronaria y de vasos supraaórticos, sin cambios. Calcificaciones intraluminales en venas cavas superior e inferior y menor calibre de vena yugular interna derecha, sugerentes de trombosis crónica sin cambios. Posible trombo calcificado intraluminal en aurícula derecha, sin variaciones. Nódulos pulmonares bilaterales de naturaleza indeterminada, sin cambios. Leve enfisema pulmonar, sin cambios. Pequeñas adenopatías hiliares derechas, inespecíficas.